Hallazgos:
Tráquea permeable con algunas imágenes de secreciones en su lumen. En el bronquio fuente derecho se observa una imagen nodular de 4 mm que no se modifica con la tos. Pulmones adecuadamente insuflados, sin imágenes de condensación ni nódulos sospechosos. Superficies pleurales y pericardio sin alteraciones. Corazón de tamaño normal. Grandes vasos mediastínicos de trayecto y calibre normales. No se observan linfonodos mediastínicos aumentados de tamaño. Esqueleto torácico sin lesiones traumáticas ni infiltrativas evidentes.

Impresión:
Imagen nodular en el bronquio fuente derecho, inespecífica. Resto del estudio sin hallazgos de significado patológico.